Descripción de hallazgos:
Árbol tráqueo-bronquial principal permeable. Dilatación del tronco de la arteria pulmonar y ramas centrales. Mide 43 mm. No se identifican defectos de llene sugerentes de trombo. Aumento de volumen de cámaras cardíacas derechas. Relación VD/VI mayor a 1. Pulmones bien insuflados, con patrón de atenuación en mosaico. Aorta de calibre normal, con placas calcificadas en sus paredes. No se observa dilatación de arterias bronquiales. No se observa derrame pleural. No se observa linfonodos mediastínicos aumentados de tamaño.

Impresión diagnóstica:
Signos sugerentes de hipertension pulmonar con sobrecarga del VD. No se observa signos directos de TEP crónico.